TC DE TÓRAX
HALLAZGOS: Vía aérea principal permeable. No se observan focos de condensación ni nódulos pulmonares sospechosos. No se observa derrame pleural. Grandes vasos mediastínicos de trayecto y calibre conservados. Corazón de tamaño normal. Linfonodos supraclaviculares bilaterales, axilares bilaterales y mediastínicos paracardiacos derechos aumentados de tamaño hasta 18 mm en la región axilar derecha.
IMPRESIÓN: Linfonodos supraclaviculares, axilares y mediastínicos aumentados de tamaño.